TC de tórax
Hallazgos: Árbol traqueo-bronquial principal permeable, con leve engrosamiento parietal bronquial difuso. Pulmones adecuadamente insuflados, sin imágenes de condensación ni nódulos sospechosos. Leve engrosamiento septal liso biapical y bibasal. Pequeña opacidad nodular en vidrio esmerilado de 4 mm apicosposterior izquierda (imagen 37). No se identifica derrame pleural ni neumotórax. Dilatación de la AI. Pericardio fino. Calcificaciones coronarias. Tronco de la arteria pulmonar dilatado, mide 36 mm de diámetro. Aorta torácica de calibre normal, con escasas placas calcificadas parietales a nivel del arco aórtico. Arteria vertebral izquierda nace desde el arco aórtico, como variante. Contacto estrecho del pericardio y la pared torácica anterior a nivel del VD, menor a 1 mm. Pequeña adenopatía paratraqueal inferior derecha de 10 mm, inespecífica. Pequeña hernia hiatal. Esqueleto torácico sin lesiones de aspecto agresivo. Cálculos menores de 5 mm en vesícula biliar. Escasa cuantía de contraste en vía urinaria escretora. Pequeño adenoma suprarrenal izquierdo sin cambios.
Impresión: Signos de congestión intersticial leve. Dilatación auricular izquierda. Dilatación del tronco de la arteria pulmonar sugerente de hipertensión pulmonar. Ateromatosis aortocoronaria. Pequeña hernia hiatal. Colecistolitiasis.